Tomografía computada de tórax
Hallazgos: Árbol traqueo-bronquial principal permeable. No se identifican imágenes de condensación. En el lóbulo medio se identifican 2 nódulos sólidos, uno de 7 mm (imagen 208) y otro subpleural de 4 mm (imagen 155). Superficies pleurales y pericardio sin alteraciones. Corazón de tamaño normal. Grandes vasos mediastínicos de calibre y trayecto conservado. Escasas placas de ateroma parcialmente calcificadas en aorta torácica. Linfonodos mediastínicos de tamaño conservado. Esqueleto torácico sin evidencia de lesión traumática ni infiltrativa.
Impresión diagnóstica: Nódulos pulmonares del lóbulo medio, de naturaleza indeterminada. Ateromatosis aórtica.